TC de tórax
Hallazgos: Traquea y bronquios principales permeables. Pulmones bien insuflados, no se observan imágenes de condensación ni nódulos pulmonares. No se observa neumotórax. Corazón de tamaño normal. No se observa derrame pericárdico. Aorta torácica permeable y de calibre conservado. Persiste gran masa sólida infiltrativa y mal delimitada que compromete la región cervical inferior, supero clavicular y la pared torácica anterolateral derecha, además del mediastino anterosuperior de similar tamaño que en estudio previo, que engloba estructuras vasculares. Su diámetro trasverso a nivel de la tercera costilla es de aproximadamente 11,5 cm. Las masas supraclaviculares izquierda, axilar izquierda y mediastínicas se observan de menor tamaño que en estudio previo. A modo de ejemplo una adenopatia yugular baja izquierda mide 36 mm vs 60 mm en estudio previo. No hay representación de la vena yugular y braquiocefálica derechas. Venas cava superior e inferior y vena ácigos permeables y de calibre conservado. Circulación colateral y persistencia del edema en hemitórax derecho. Han disminuido significativamente el edema generalizado y el derrame pleural derecho. Esqueleto torácico sin alteraciones.
Impresión: Control de síndrome linfoproliferativo con masas cervicales, supraclaviculares izquierdas y mediastínicas, de menor tamaño que en estudio previo. La masa axilar derecha permanece sin variación. Oclusión de venas yugular y subclavia derechas. Edema generalizado y derrame pleural en disminución.